INFORME DE TC DE TÓRAX

ANTECEDENTES CLÍNICOS:
Tos en estudio.

HALLAZGOS:
Examen realizado en espiración y con algunos artefactos de movimiento que limitan parcialmente la evaluación. Tráquea y bronquios permeables. Leve engrosamiento de paredes bronquiales. No se observan focos de condensación, nódulos o signos inflamatorios en la vía aérea distal. No hay evidencia de una enfermedad intersticial. Bandas atelectásicas en el segmento anterior del lóbulo superior derecho. Superficies pleurales normales. Leve dilatación de la aorta ascendente, mide 42 mm. El tronco de la arteria pulmonar mide 32 mm. Placas de ateroma en la pared aórtica. Corazón de tamaño normal. Linfonodos hiliares y mediastínicos normales. Hernia hiatal por deslizamiento. Nódulo tiroideo izquierdo de 14 mm. Estructura ósea sin lesiones.

IMPRESIÓN:
No se observan signos inflamatorios o de enfermedad intersticial en el parénquima pulmonar. Aumento de calibre de la aorta ascendente y de la arteria pulmonar. Hernia hiatal por deslizamiento.